Tomografía computada de tórax

Hallazgos:
La cavidad está ocupada por aproximadamente un 70% de líquido y un 30% de gas. Colgajo muscular en el tercio superior del hemitórax derecho que ocluye parcialmente la ventana torácica, con salida de contenido líquido y gas hacia la pared toracica. Arbol traqueo-bronquial principal izquierdo permeable. Pulmón izquierdo hipoinsuflado. Opacidades en vidrio esmerilado de predominio peribroncovascular probablemente de naturaleza inflamatoria-infecciosa. No se identifican focos de condensación ni nódulos mayores a 5 mm. Corazón de tamaño normal. Moderado derrame pericárdico. Grandes vasos mediastínicos de trayecto y calibre conservado. Vía venosa central yugular derecha con extremo distal en vena cava superior. No se identifican linfonodos mediastínicos aumentados de tamaño. Esqueleto torácico sin lesiones destructivas. Lesiones focales hepáticas hipodensas bilaterales, sin cambios.

Impresión diagnóstica:
Cambios post quirúrgicos de pleuroneumonectomía derecha, resección diafragmática, pericárdica y 6° costilla derecha, con disminución del gas intracavitario respecto al estudio previo. Ventana torácica con oclusión parcial por colgajo muscular, que determina salida de líquido y gas hacia el tejido intermuscular y celular subcutáneo.